Tomografía computada de tórax

Hallazgos:
Examen limitado por adquisición en espiración. Vía aérea principal permeable. No se observa focos de condensación ni nódulos pulmonares sospechosos. Dos pequeños nódulos de 2 mm en el lóbulo superior derecho, inespecíficos. Imagen quística de 9 mm en el segmento ápico-posterior del lóbulo superior izquierdo. Algunas opacidades en vidrio esmerilado bilaterales de aspecto hipoventilatorio. Grandes vasos mediastínicos de trayecto conservado. Corazón de tamaño normal. Linfonodos mediastínicos de tamaño normal. Tiroides aumentada de tamaño con un nódulo parcialmente calcificado en la unión del istmo con el lóbulo derecho de 16 mm. Placas de ateroma calcificadas parietales aórticas. Hernia hiatal por deslizamiento por ascenso del fondo gástrico al tórax.